TC DE TÓRAX

HALLAZGOS:
Arbol traqueobronquial principal permeable, con engrosamientos bilaterales de la pared de bronquios segmentarios y subsegmentarios. Bronquiectasias cilíndricas en los lóbulos inferiores, mayor a izquierda. Grandes vasos mediastínicos de calibre y trayecto normales Enfisema centrilobulillar bilateral moderado, de predominio en lóbulos superiores. Nódulo pulmonar sólido periférico de 9.4 mm en segmento basal lateral de LID (imagen 108). Opacidades nodulares y en vidrio esmerilado peribronquiales y periféricas en los lóbulos inferiores, mayores a izquierda, de aspecto inflamatorio. Leves cambios cicatriciales apicales. Calcificaciones en la pared de la aorta torácica, tronco arterial braquiocefálico y arteria subclavia izquierda. Corazón de tamaño normal con calcificaciones en arterias coronarias y plano valvular aórtico. No se observan lesiones óseas torácicas destructivas.

IMPRESIÓN:
Enfisema pulmonar moderado. Bronquiectasias en lóbulo inferiores de predominio izquierdo. Pequeños focos de condensación y vidrio esmerilado bibasales de aspecto inflamatorio-infeccioso. Nódulo pulmonar en LID, de naturaleza indeterminada. Ateromatosis aortocoronaria.